TC de tórax
Antecedentes clínicos: Examen postoperatorio de restitución del tránsito. Obs tromboembolismo pulmonar.
Descripción de hallazgos: En el territorio vascular pulmonar no se observan defectos de llene que sugieran trombos. El tronco de la arteria pulmonar mide 31 mm. Corazón de tamaño normal, sin signos de sobrecarga derecha. Aorta de trayecto y calibre conservado. Linfonodos hiliares y mediastínicos normales. Vía aérea permeable. Secreciones en la tráquea. Atelectasias en ambos lóbulos inferiores. No se observa derrame pleural. Estructura ósea sin lesiones destructivas o infiltrativas. Lesión de estirpe lipomatosa medial al músculo serrato derecho.
Impresión diagnóstica: Examen sin evidencias de tromboembolismo pulmonar. Atelectasia de lóbulos inferiores.